Informe de TC de tórax

Hallazgos:
Adecuado contraste de la arteria pulmonar y sus ramas principales. No se observa defectos de llene sugerentes de trombos. Tronco arterial pulmonar de calibre normal, mide 23 mm de diámetro. Corazón aumentado de tamaño a expensas de las cámaras derechas. No se observa derrame pericárdico. Ateromatosis calcificada coronaria. Aorta torácica de calibre normal, permeable. Linfonodos mediastínicos aumentados de tamaño hasta 15 mm en el grupo subcarinal. No se observa derrame pleural. Vía aérea principal permeable. Extenso compromiso pulmonar bilateral con elementos de fibrosis, de predominio en ambas bases, caracterizado por panal, bronquiectasias por tracción y retículo periférico, de similar extensión que en estudio previo. No se observa focos de condensación ni nódulos sospechosos. Secuelas de fracturas costales bilaterales, sin cambios.

Impresión:
Examen sin evidencias de tromboembolismo pulmonar. Cardiomegalia a expensas de cámaras derechas. Enfermedad pulmonar difusa con elementos de fibrosis, con patrón compatible con UIP, sin variaciones significativas con respecto a estudio previo. Adenopatías mediastínicas de leve mayor tamaño. Ateromatosis coronaria.